Tomografía computada de tórax

Hallazgos:
Árbol traqueo-bronquial principal permeable. No se identifica imágenes de condensación ni nódulos. Pequeña calcificación en el lóbulo medio de 3 mm (imagen 194), benigno. Superficies pleurales y pericardio sin alteraciones. Corazón de tamaño normal. Grandes vasos mediastínicos de trayecto y calibre normales. No se observan linfonodos mediastínicos ni hiliares mayores de 10 mm. Linfonodo supraclavicular derecho de 8 mm, inespecífico. Tiroides no visualizada. Esqueleto torácico sin lesiones traumáticas ni destructivas. Presencia de tejido tímico en mediastino anterior.

Impresión:
Examen sin hallazgos sugerentes de compromiso secundario su patología de base.